TC DE TÓRAX
HALLAZGOS: Árbol tráqueo-bronquial principal permeable. Grandes vasos mediastínicos de trayecto y calibre normal. No hay cambios respecto a los nódulos de base pulmonar izquierda y língula. Tampoco presenta variaciones respecto a los pequeños engrosamientos pleurales izquierdos. No se observa derrame pleural. No se observa linfonodos mediastínicos aumentados de tamaño. Corazón de tamaño normal. Calcificaciones de arteria coronaria izquierda.
IMPRESIÓN DIAGNÓSTICA: Pequeños nódulos pulmonares izquierdos, sin cambios respecto a examen previo.